TC de tórax
Hallazgos: Vía aérea principal permeable. No se observa focos de condensación. Nódulo de 4 mm sólido en el segmento basal lateral del lóbulo inferior izquierdo (imagen 207). Pequeños nódulos calcificados subpleurales basales derechos, inespecíficos, benignos. No se observa derrame pleural. Superficie pleural lisa. Grandes vasos mediastínicos permeables y de calibre normal. Corazón de tamaño normal. No se observa derrame pericárdico. Linfonodos mediastínicos de tamaño normal. Esqueleto torácico sin lesiones traumáticas o destructivas.
Impresión: Pequeño nódulo pulmonar en el lóbulo inferior izquierdo, de naturaleza indeterminada.